TOMOGRAFÍA COMPUTADA DE TÓRAX

HALLAZGOS:
Árbol tráqueo-bronquial principal permeable. No se observa imágenes de condensación ni nódulos sospechosos. Nódulo de 2 mm en segmento apical del LSD, sin cambios (imagen 80). La opacidad pulmonar focal del lóbulo inferior derecho del segmento basal posterior ha disminuido de tamaño y densidad, actualmente corresponde a un área de vidrio esmerilado con leve retracción bronquiolar adyacente, de aproximadamente 19 mm. Superficies pleurales y pericardio sin alteraciones. Corazón de tamaño normal. Grandes vasos mediastínicos de calibre y trayecto conservados. Placas de ateroma parcialmente calcificadas aórticas en troncos supraaórticos y aorta descendente. No se observa linfonodos mediastínicos aumentados de tamaño. Pequeña hernia hiatal por deslizamiento, sin cambios. Bocio multinodular, de menor tamaño que estudio previo. No se observa lesiones óseas destructivas.

IMPRESIÓN DIAGNÓSTICA:
Disminución de tamaño y densidad de la opacidad pulmonar focal del lóbulo inferior derecho. Ateromatosis aórtica. Bocio nodular. Pequeña hernia hiatal.